INFORME DE TC DE TÓRAX

HALLAZGOS:
Vía aérea principal permeable, bronquiectasias cilíndricas bibasales y, además, varicosas y quísticas en el segmento basal anteromedial del lóbulo inferior izquierdo. No se observa focos de condensación ni nódulos pulmonares de carácter sospechoso. Pequeño quiste aéreo pared fina en el segmento lateral del lóbulo medio, inespecífico. Tampoco derrame pleural. Grandes vasos mediastínicos de calibre normal. Pequeña calcificación en el origen del tronco arterial braquiocefálico derecho. Corazón de tamaño normal, sin derrame pericárdico. Calcificaciones en arterias coronarias. No se observaron adenopatías ni lesiones óseas de carácter agresivo. Cambios degenerativos en columna vertebral. Algunos divertículos en las porciones visibles del colon, sin signos de complicación.

IMPRESIÓN DIAGNÓSTICA:
Bronquiectasias bilaterales, mayores en el lóbulo inferior izquierdo. Ateromatosis coronaria.